Antecedentes clínicos de Ca de recto en control. Se dispone de tomografía computada previa del 14 de noviembre del 2017 para comparar. Hallazgos. Tráquea y bronquios de calibre normal, permeables. No se han agregado lesiones nodulares pulmonares ni áreas de condensación. No hay evidencias de derrame pleural. Corazón de tamaño y configuración normales. Calcificaciones en arterias coronarias. Arteria pulmonar de calibre normal. Aorta de calibre y trayecto normales. Calcificación aislada valvular aórtica. No se identifica adenopatías en mediastino. No se han agregado lesiones óseas destructivas. Leves cambios degenerativos de la columna dorsal. Nódulo tiroideo izquierdo de 14 mm.

IMPRESIÓN DIAGNÓSTICA:
Examen sin evidencia diseminación al tórax por su enfermedad base. Nódulo tiroideo izquierdo.